INFORME DE TC DE TÓRAX

DESCRIPCIÓN DE HALLAZGOS:
Tráquea y bronquios principales permeables. Estructuras vasculares mediastínicas sin alteraciones. No se observa linfonodos mediastínicos aumentados de tamaño. No se observa nódulos pulmonares. No se observa linfonodos mediastínicos aumentados de tamaño.

IMPRESIÓN:
Examen sin signos de diseminación intratorácica de su enfermedad de base.